Hallazgos: Árbol tráqueo bronquial principal permeable. Se ha re-expandido el lóbulo inferior izquierdo. No se observan focos de condensación. Nódulo pulmonar sólido en el segmento basal posterior izquierdo de 5 mm. (imagen 100). Se identifica un segundo nódulo en el segmento superior del lóbulo inferior derecho de 3 m. (imagen 122). Quiste del espacio aéreo aislado basal izquierdo de 7 mm. No se observa derrame pleural. Corazón de tamaño normal. Pericardio sin alteraciones. Grandes vasos mediastínicos de calibre y trayecto normales. No se observa linfonodos mediastínicos aumentados de tamaño. Esqueleto torácico sin lesiones óseas traumáticas ni destructivas evidentes.
Impresión: Examen sin hallazgos sugerentes de compromiso infeccioso en el tórax. Pequeños nódulos pulmonares inespecíficos.